Informe de TC de tórax

Hallazgos:
Se logra adecuado contraste a nivel de arteria pulmonar y sus ramas segmentarias. No se identifican defectos de llene endoluminales compatibles con trombos. Arteria pulmonar de calibre normal, mide hasta 23 mm de diámetro máximo. La relación ventrículo derecho - ventrículo izquierdo es menor a 1 y no se observa desviación del tabique interventricular hacia la izquierda. Aorta torácica y troncos arteriales supra aorticos de calibre normales y permeables, con placas de ateromas calcificadas parietales. Corazón de tamaño normal, sin derrame pericardico. Árbol tráqueo-bronquial principal de calibre normal y permeable. Foco de condensación con broncograma aereo en el segmento basal posterior del lóbulo inferior izquierdo. Algunas bronquiectasias por tracción y elementos cicatriciales en basales derecho. No hay derrame pleural ni neumotórax. No se observa linfonodos mediastínicos mayores a 10 mm.

Impresión diagnóstica:
Examen negativo para tromboembolismo pulmonar actual. Foco de condensación basal posterior izquierda, de aspecto neumónico. Ateromatosis calcica aórtica.